TC de tórax
Hallazgos. Aorta torácica trayecto y calibre conservado. Placas de ateroma gruesas y morfología irregular, algunas hipodensas o parcialmente calcificadas en el cayado aórtico,. También se observan placas de ateroma en la aorta descendente, algunas de contorno levemente irregular. Troncos supraaórticos permeables de calibre conservado. La carótida izquierda nace del tronco braquiocefálico y su región proximal presenta placas de ateroma de contorno irregular. Arterias vertebrales permeables de calibre conservado. Arteria pulmonar levemente aumentada de calibre, mide 31 mm. Corazón de tamaño normal. Calcificaciones en el anillo la válvula mitral. Linfonodos mediastínicos de tamaño normal. Tráquea y bronquios permeables. Persisten los hallazgos de un retículo periférico subpleural y signos fibrosis medial sin cambios. No se identifican focos de condensación o nódulos mayores de 4 mm. Superficies pleurales normales. Fractura por aplastamiento de T9.
Impresión: Ateromatosis aórtica y de troncos supraaórticos con placas de ateroma complejas. Reticulado subpleural y fibrosis medial sin variaciones.